TC de tórax

Hallazgos:
Válvula aórtica protésica Endoprótesis cubriendo el origen de la arteria subclavia izquierda y extremo distal en la aorta descendente media, la cual presenta llene con contraste del lumen falso en el aspecto lateral izquierdo de su anclaje distal que asciende por aproximadamente 5 cm hacia proximal. La aorta descendente y abdominal presentan mayor calibre que en el estudio previo. En la región distal de la endoprótesis mide 59 mm y medía 44 mm., inmediatamente distal medía 54 mm y mide 59 mm en este control y en la región supradiafragmática medía 54 mm y mide actualmente 60 mm. También se observa mayor diámetro en la aorta abdominal. El resto de la aorta torácica hacia distal es de aspecto tortuoso y con un flap de disección que se extiende desde el tercio distal de la aorta torácica descendente hacia el abdomen, presentando lumen falso permeable, sin trombosis evidente en este segmento y algunas zonas de dehiscencia del flap que generan fenómenos de reentrada. Escasas placas calcificadas marginales de la pared aórtica. Recambio valvular aórtico con próstesis valvular mecánica. Bypass protésico entre carótida y subclavia izquierda permeable. Medidas de la aorta: Segmento Medida (mm) Anillo valvular aórtico 30 Porción sinusal 42 Unión sino-tubular 38 Aorta ascendente proximal 42 Aorta ascendente distal 39 Arco aórtico transverso 44 Arco aórtico distal 47 Istmo 46 Aorta descendente (máximo) 60 Aorta infradiafragmática 59 Tronco de la arteria pulmonar de 29 mm de diámetro. Corazón de tamaño normal. Linfonodos mediastínicos de tamaño normal. Superficies pleurales y pericardio sin alteraciones. Árbol traqueo-bronquial principal permeable. Atelectasias subsegmentarias bibasales escasas. No se observan imágenes de condensación ni nódulos. Alambres de esternotomía en línea media, sin signos de fractura. Esqueleto torácico sin lesiones.

Impresión:
Disección aórtica Stanford B. Endoprótesis aórtica y bypass carótido-subclavio, sin signos de complicación actual. Aumento significativo de calibre de la aorta descendente al comparar con estudio anterior. Recambio valvular aórtico con prótesis valvular mecánica. Escasas atelectasias subsegmentarias bibasales.